Informe de TC de tórax
Descripción de hallazgos: Examen limitado por imposibilidad de inyectar contraste. Opacidades reticulares de distribución difusa que comprometen ambos campos pulmonares asociadas a bronquiectasias y bronquioloectasias por tracción, de predominio inferior. En segmento anterior de LSI se observa una lesión cavitada, de aproximadamente 25 mm en su eje anteroposterior, con amplio contacto con la superficie pleural, de pared gruesa e irregular. Se observa otra lesión cavitada de 14 mm en segmento posterior de LSD. Enfisema centrolobulillar y paraseptal de predominio en lóbulos superiores Vasos mediastínicos de trayecto normal. La arteria pulmonar presenta aumento de su calibre, mide 32 mm a nivel de la bifurcación. Extensas calcificaciones aórticas y coronarias. No se observa derrame pleural. Linfonodo mediastínico en ubicación paratraqueal inferior derecha aumentado de tamaño, mide 11. Corazón de tamaño normal. Hernia hiatal por deslizamiento.
Impresión: Lesiones cavitadas bilaterales. Considerar patología infecciosa vs neoplásica. Fibrosis pulmonar avanzada. Enfisema pulmonar. Dilatación de la arteria pulmonar. Hernia hiatal.